TC DE TÓRAX
HALLAZGOS: Aorta ascendente de calibre conservado, persiste engrosamiento parietal circunferencial que se extiende desde la unión sinotubular hasta el arco, de leve menor cuantía, la pared mide hasta 4 mm con realce y aumento de la atenuación del tejido adiposo adyacente. Vasos supraaórticos sin alteraciones. El origen de las arterias coronarias impresiona normal, sin cambios inflamatorios. Árbol traqueo bronquial permeable. No se observa imágenes de condensación ni nódulos sospechosos. Superficie pleural sin alteraciones. Corazón de tamaño normal. No se observa derrame pericárdico. No se observa defecto de llene de las ramas de la arteria pulmonar. No se observa linfonodos mediastínicos aumentados de tamaño. Nódulo retroesternal en mediastino anterior, bien definido, descrito en estudio previo, mide 28 mm actualmente, presenta realce con fase contrastada, sin cambios. Hernia hiatal por deslizamiento.
IMPRESIÓN: Aortitis ascendente, con leve disminución del compromiso inflamatorio. Nódulo de mediastino anterior, estable en tamaño. Hernia hiatal.